INFORME DE TC DE TÓRAX

Antecedentes clínicos de Elispot positivo en noviembre del 2018. Hallazgos. Tráquea y bronquios de calibre normal, permeables. No se identifican áreas de condensación, signos de bronquiolitis infecciosa ni lesiones nodulares pulmonares. No se observa derrame pleural. Corazón de tamaño normal. Arteria pulmonar de calibre conservado. Aorta de calibre y trayecto normales. No se identifican adenopatías mediastínicas ni axilares. Leve ascenso de la unión esofagogástrica, con caracteres de hernia hiatal. Diminución difusa del coeficiente de atenuación hepático. No se identifican lesiones óseas. Cambios degenerativos de la columna dorsal.

IMPRESIÓN:
Pequeña hernia hiatal por deslizamiento. Esteatosis hepática difusa.